TOMOGRAFÍA COMPUTADA DE TÓRAX
HALLAZGOS: Tráquea y bronquios principales permeables. Estructuras vasculares mediastínicas de trayecto y calibre normales. Escasas calcificaciones en el arco aórtico. No se observa linfonodos mediastínicos aumentados de tamaño. Corazón de tamaño normal. Pericardio fino. No se identifican nódulos pulmonares sospechosos. Persisten escasas densidades reticulares corticales en el segmento lateral del lóbulo medio, sin cambios.
IMPRESIÓN: Sin evidencia de diseminación intratorácica